TC DE TÓRAX
HALLAZGOS: Examen técnicamente adecuado, con buena opacificación de la arteria pulmonar y sus ramas. No se observan defectos de llene en el árbol arterial pulmonar sugerentes de trombos intraluminales. Tronco de la arteria pulmonar mide 27 mm. Cámaras cardíacas de tamaño conservado, con relación VD/VI menor a 1. Grandes vasos mediastínicos sin alteraciones. La aorta ascendente mide aproximadamente 27 mm la descendente mide 23 mm de diámetro. Aterosclerosis aórtica y coronaria. No se observan lilnfonodos mediastínicos aumentados de tamaño. Superficies pleurales y pericardio sin alteraciones. Árbol traqueo-bronquial principal permeable. Atelectasia lineal en el segmento apicoposterior del lóbulo superior izquierdo y parcialmente en el segmento superior del lóbulo inferior izquierdo de aspecto postactínico. Esqueleto torácico sin alteraciones. Cambios quirúrgicos mamarios izquierdos. Pequeño nódulo tiroideo de 7 mm. Hernia hiatal por deslizamiento y pequeñas hernias diafragmáticas posteriores.
IMPRESIÓN DIAGNÓSTICA: Banda cicaticial de aspecto postactínico e el pulmón izquierdo. Mastectomia izquierda. Aterosclerosis aórtica y coronaria.